Tomografía computada de tórax

Hallazgos:
Árbol traqueo-bronquial principal permeable. No se observa foco de condensación. Nódulo pulmonar sólido de 4 mm en el segmento anterior del lóbulo superior derecho (imagen 103). Mínimo enfisema centrolobulillar en el lóbulo inferior izquierdo. Superficie pleural y pericardio sin alteraciones. Corazón de tamaño normal. Grandes vasos mediastínicos de calibre y trayecto normales. Dilatación de arterias bronquiales desde el arco aórtico y aorta descendente proximal, hasta 2,3 mm. No se observa linfonodos mediastínicos aumentados de tamaño. Esqueleto torácico sin lesiones traumáticas ni infiltrativas evidentes. Cambios degenerativos en la columna dorsal. Signos de mastectomía izquierda.

Impresión:
Nódulo pulmonar del lóbulo superior derecho, de naturaleza indeterminada. Leve dilatación de arterias bronquiales. Mínimo enfisema pulmonar.